Hallazgos: Tráquea y bronquios principales permeables. Pulmones poco insuflados, sin imágenes de condensación. Atelectasias pequeñas en ambos lóbulos inferiores. No observo nódulos o masas sospechosos. Leve enfisema pulmonar. Corazón y vasos mediastino de calibre y trayecto conservados, ateroma leve del arco aórtico y aorta descendente. No observo adenopatías mediastínicas.
Impresión diagnóstica: Pequeñas atelectasias basales, discreto ateroma de la aorta torácica.